TC de tórax

Hallazgos:
Tráquea y bronquios principales permeables. No se observan focos de condensación pulmonares ni nódulos sospechosos. Finas bandas parenquimatosas del lóbulo superior derecho y del lóbulo medio. Superficies pleurales sin alteraciones. Corazón de tamaño normal. Pericardio fina. Grandes vasos mediastínicos de trayecto y calibre normal. No se observan linfonodos aumentados de tamaño. Pequeña hernia hiatal . Esqueleto tóracico sin lesiones traumáticas ni destructivas. Disminución difusa de la densidad hepática. Nódulo suprarrenal izquierdo con densidad promedio de -3 UH, de 18 mm.

Impresión:
Pequeña hernia hiatal. Esteatosis hepática difusa. Nódulo suprarrenal izquierdo compatible con adenoma.